TOMOGRAFÍA COMPUTADA DE TÓRAX

DESCRIPCIÓN DE HALLAZGOS:
Examen técnicamente adecuado, con buena opacificación de la arteria pulmonar y sus ramas. No se observan defectos de llene en el árbol arterial pulmonar principal y segmentario compatibles con trombos. Aumento de calibre del tronco de la arteria pulmonar de 30 mm de diámetro. Cámaras cardiacas aumentadas de tamaño, con relación VD/VI < 1. Ateromatosis aórtica. Tráquea y bronquios principales permeables. Cánula de traqueostomía en posición baja. Sonda enteral esofágica con extremo distal a nivel duodenal. Pulmones poco insuflados, opacidades reticulares gruesas asociado a áreas de aumento de densidad en vidrio esmerilado, bronquiectasias por tracción y algunas imágenes quísticas de paredes finas hacia las bases, sin cambios significativos respecto a estudio previo. No han aparecido focos de condensación. No se observa derrame pleural. Ha aparecido leve neumomediastino. No se observa colecciones mediastínicas. Aplastamiento vertebral de la octava vértebra dorsal y primera lumbar, sin cambios. Vía venosa subclavia derecha con extremo distal en vena cava superior. Voluminosa hernia hiatal, sin variaciones.

IMPRESIÓN DIAGNÓSTICA:
Leve neumomediastino de reciente aparición. Enfermedad pulmonar difusa con elementos de fibrosis, sin cambios significativos. Signos de hipertensión pulmonar. Hernia hiatal. Resto del examen sin variación.